Hallazgos:
Leve prótesis valvular aórtica, a nivel de la raíz llama la atención dilatación de la porción sinusal, que alcanza un diámetro anteroposterior de 5,5 cm y posteriormente se identifica la anastomosis con prótesis aórtica ascendente, la cual muestra un pliegue, sin observar pseudo aneurisma ni signos de extravasación. El arco aórtico es de calibre normal. La aorta descendente levemente dilatada hasta 4,3 cm de calibre. Extensa ateromatosis a placas calcificadas que compromete toda la aorta torácica, no se observa estenosis luminal, flap de disección, ni hematoma periaórtico. Troncos supraóarticos permeables, llama la atención importante ateromatosis del tronco arterial braquiocefálico. No hay derrame pleural ni pericárdico. El corazón es de tamaño normal. No observo adenopatías mediastínicas. Escasas imágenes de enfisema del parénquima pulmonar, sin otras alteraciones. Cerclaje de alambre esternal, con signos de consolidación ósea esternal madura.

Impresión:
Control de prótesis valvular y de la aorta torácica, dilatación de la porción sinusal y leve dilatación de aorta descendente, extensa ateromatosis de la aorta torácica.